Tomografía computada de tórax
Hallazgos: Cambios quirúrgicos de lobectomía inferior derecha. Árbol traqueo-bronquial principal permeable. No se identifican imágenes de condensación. Nódulo en vidrio esmerilado en el segmento anterior del lóbulo superior izquierdo, de 5 mm, sin cambios significativos (imagen 74). Tenue opacidad nodular en vidrio esmerilado de 4mm en segmento anteromedial del lóbulo inferior izquierdo (imagen 223), que tampoco ha variado con respecto a estudios desde agosto de 2017. No han aparecido otros nódulos. Superficies pleurales y pericardio sin alteraciones. Corazón de tamaño normal. Grandes vasos mediastínicos de trayecto y calibre normal. Escasas placas calcificadas parietales aórticas. No observo linfonodos mediastínicos mayores a 10 mm. Cambios degenerativos de la columna dorsal. No se observan lesiones óseas traumáticas ni destructivas.
Impresión diagnóstica: Control de cáncer pulmonar operado, sin signos de recidiva. Nódulo en vidrio esmerilado en lóbulo superior izquierdo, estable con respecto a estudio previo. Ateromatosis aórtica leve.